Hallazgos:
Árbol traqueo bronquial principal permeable. Parénquima pulmonar de estructura conservada, sin focos de condensación. Nódulo pulmonar calcificado de 2 mm en segmento anterior de LSD. Nódulo pulmonar de 2 mm en segmento posterior de LSD. Nodulo de 3.6 mm en segmento lingular superior. Nódulo pulmonar de 4 mm en segmento basal anteromedial de LII. Superficies pleurales sin alteraciones. Grandes vasos mediastínicos de calibre normal. Corazón de tamaño normal. Pericardio sin alteraciones. Linfonodos mediastínicos de tamaño normal. Esqueleto torácico sin alteraciones.

Impresión:
Nódulos pulmonares sin cambios comparado con examen previo.